Tomografía computada de tórax

Hallazgos:
Adecuada opacificación del territorio vascular pulmonar. Signos de trombosis venosa crónica en ambos lados con trombos de aspecto lineal que siguen el trayecto de la arteria interlobar y los segmentos basales en ambos lados. Estos trombos no presentan variaciones al comparar con estudio de noviembre del 2008. No se han agregado signos de trombosis aguda. Grandes vasos de calibre y configuración normal. Corazón de tamaño normal. Adyacente a la pared lateral del ventrículo derecho i contactando con el pericardio se observa una imagen ovalada, con densidad líquida, que mide 4 x 1.3 cm y no presenta cambios al comparar con estudio anterior. En el parénquima no se observan focos de condensación, ni signos de enfermedad intersticial. No hay evidencias de atrapamiento aéreo.

Impresión:
Signos tomográficos compatibles con tromboembolismo pulmonar crónico, sin cambios significativos al comparar con estudio previo de Noviembre del 2008. Formación quistica en el ángulo cardiofrénico derecho con aspecto de un quiste pericárdico, también sin variaciones.